INFORME DE TC DE TÓRAX

DESCRIPCIÓN DE HALLAZGOS:
Árbol traqueo-bronquial principal permeable. Pequeño traqueocele posterolateral derecho. En el lóbulo superior derecho se identifica una masa subpleural con densidad de partes blandas y bordes espiculados, que mide 31 x 57 x 56 mm y provoca retracción de bronquios subsegmentarios y estructuras vasculares. Se asocia a engrosamiento y una imagen nodular de la pleura parietal adyacente de 8 mm. Nódulo sólido subpleural de 9 mm, basal lateral izquierdo (imagen 235). Patrón reticular subpleural bilateral y homogénea, de predominio medio - basal, asociado a bronquiectasias por tracción aisladas. No se observa canal. Tenue opacidad peribroncovascular ápico posterior izquierda de densidad en vidrio esmerilado. No se observan focos de condensación. Quiste aéreo de 20 mm en el segmento superior del LII. No se identifica derrame pleural ni neumotórax. Corazón de tamaño normal. Derrame pericárdico leve. Calcificaciones coronarias y del plano valvular aórtico. Grandes vasos mediastínicos de trayecto y calibre normales. El tronco de la arteria pulmonar mide 27 mm. Ateromatosis cálcica del arco aórtico, vasos supraórticos y aorta descendente. Adenopatías subaórtica de 13 mm. Lesión osteolítica con fractura de hueso patológico del cuerpo vertebral y elementos posteriores de T4, con componente de partes blandas que compromete el foramen izquierdo y el canal medular. Hemangioma del cuerpo vertebral de T6. Masa cervical izquierda, que impresiona depender del lóbulo tiroideo izquierdo, de densidad heterogénea y que mide 26 x 40 x 53 mm. Pectum excavatum.

IMPRESIÓN:
Masa pulmonar en el LSD de aspecto neoplásico, que impresiona comprometer la pleura parietal. Nódulo pulmonar en el lóbulo inferior izquierdo y adenopatía subaórtica, de aspecto secundario. Fractura en hueso patológico del cuerpo vertebral T4 con extensión del componente de partes blandas hacia el canal medular. Enfermedad pulmonar intersticial difusa con patrón indeterminado para UIP. Opacidad en vidrio esmerilado peribroncovascular del lóbulo superior izquierdo, de aspecto inflamatorio - infeccioso. Derrame pericárdico leve. Ateromatosis aortocoronaria y supraaórtica. Masa tiroidea izquierda que se sugiere estudiar dirigidamente.